Informe de TC de tórax
Hallazgos: Traquea y bronquios permeables, de calibre conservado. Bandas atelectásicas subsegmentarias basales bilaterales. Nódulo de 5 mm en el LM (imagen 96). Pequeño nódulo de 3 mm en este mismo lóbulo periférico. Superficies pleurales normales, sin derrame. Grandes vasos del mediastino de trayecto y calibre normal. El tronco de la arteria pulmonar mide 27 mm. Placas de calcio en arterias coronarias. Corazón de tamaño normal. No se observan adenopatías hiliares o mediastínicas. Circulación colateral esofágica y periesofágica.. Nódulo tiroideo derecho de 2,8 cm. No se observan lesiones óseas. Signos de daño hepático crónico de hipertensión portal. Ascitis. Colelitiasis.
Impresión diagnóstica: Pequeño nódulo pulmonar derecho naturaleza indeterminada. Atelectasias subsegmentarias basales. Varices esofágicas. Aterosclerosis aórtica. Nódulo tiroideo derecho.